Informe de TC de tórax

Hallazgos:
Árbol traqueo-bronquial principal permeable. Pulmones adecuadamente insuflados, sin imágenes de condensación. Nódulo paracisural izquierdo (imagen 199), compatible con linfonodo intraparenquimatoso, sin cambios. Nódulo poligonal de 6 mm en el segmento basal lateral del lóbulo inferior derecho (imagen 251), también sin cambios. Superficies pleurales y pericardio sin alteraciones. Corazón de tamaño normal. Grandes vasos mediastínicos de trayecto y calibre normales. No se observa linfonodos mediastínicos aumentados de tamaño. Esqueleto torácico sin lesiones destructivas ni infiltrativas evidentes.

Impresión diagnóstica:
Pequeño nódulo en lóbulo inferior derecho sin cambios.